Descripción de hallazgos: Tráquea y bronquios centrales permeables de calibre normal. Parénquima pulmonar de volumen y arquitectura conservados. Cicatriz lineal retráctil en el vértice pulmonar izquierdo, secuela de radioterapia. Nódulo mal delimitado de 5 mm en lóbulo inferior izquierdo (imagen 242). Nódulo subpleural 3 mm en lóbulo inferior derecho (imagen 288). Tenues nódulos en vidrio esmerilado bilaterales de predominio en lóbulos inferiores. Quiste de contenido aéreo de 20 mm en el lóbulo superior derecho, con discreto engrosamiento focal de la pared hacia aspecto posterosuperior, que parece corresponder a estructura vascular, se sugiere controlar. Corazón y grandes vasos del mediastino de calibre y trayecto normal. No observo adenopatías mediastínicas. Aorta torácica presenta placas ateromatosas del cayado, y segmento torácico descendente. No se demostró lesiones óseas. Cambios postquirúrgicos en mama izquierda, y lesión nodular de 28 mm, parcialmente calcificada en la axila que se sugiere evaluar dirigidamente con ultrasonido.
Impresión: Control de neoplasia mamaria. Imagen nodular parcialmente calcificada en axila izquierda, que se sugiere evaluar dirigidamente con ultrasonido. Pequeños nódulos bilaterales en vidrio esmerilado, y nódulos pulmonares sólidos de aspecto indeterminado. Ateromatosis aórtica. Quiste pulmonar con un pequeño engrosamiento parietal según lo descrito.